TC de tórax

Hallazgos:
Vía aérea principal permeable. Persistencia de los nódulos pulmonares bilaterales sólidos de hasta 5 mm (imágenes 84, 158, 159, 212, 239, 266y 222), que impresionan de similar tamaño. Un pequeño nódulo en el lóbulo inferior izquierdo (imagen 271), impresiona haber aumentado discretamente de tamaño, actualmente mide 6 mm (previo 5 mm), aunque en estimación semiautomática de su volumen no ha variado significativamente (previo 0,181 ml y actual 0, 193 ml). No han aparecido nuevos nódulos. Leve enfisema paraseptal y las trazas de centrolobulillar. Bulla subpleural adyacente a cisura mayor y quistes pulmonares asociado, sin cambios. Banda atelectásica en lóbulo inferior izquierdo asociado a bronquiectasias y bronquiolectasias cilíndricas, sin cambios. No se observa focos de condensación ni derrame pleural. Corazón de tamaño normal. Pericardio sin alteraciones. Grandes vasos mediastínicos de calibre y trayecto conservado. Placas de ateroma parcialmente calcificadas en aorta y troncos supra aórticos. No se observan linfonodos mediastínicos aumentados de tamaño Reservorio de quimioterapia pectoral izquierdo con extremo distal del catéter en vena innominada. Pequeña hernia hiatal por deslizamiento. Esqueleto torácico sin lesiones traumáticas ni infiltrativas evidentes. Nódulos tiroideos hipodensos bilaterales.

Impresión:
Control cáncer de colon. Nódulos pulmonares bilaterales sin cambio significativo. Resto sin variación.